Tomografía computada de tórax
Hallazgos: Árbol traqueo-bronquial principal permeable, con bronquiectasias cilíndricas y varicosas bilaterales. Múltiples imágenes quísticas pulmonares bilaterales de predominio basal, bilateral, sin cambios, la mayor de 5,5 cm en el lóbulo inferior izquierdo. Persisten bandas atelectásicas en ambos lóbulos inferiores y lóbulo medio. Tenue opacidad en vidrio esmerilado pulmonar bilateral, sin cambios. Nódulos pulmonares bilaterales algunos calcificados, el de mayor tamaño ubicado en el segmento basal posterior del lóbulo inferior derecho que mide 25 mm, sin cambios. Sutura en la periferia del lóbulo inferior derecho. Superficies pleurales y pericardio sin alteraciones. Corazón de tamaño normal. Grandes vasos mediastínicos de calibre y trayecto conservado. No se observa linfonodos mediastínicos aumentados de tamaño. Cambios post quirúrgicos en el tercio inferior del esófago. Reservorio de quimioterapia suprapectoral izquierdo y catéter con su extremo distal en vena cava superior. Esqueleto torácico sin lesiones traumáticas ni destructivas. Leve espondilosis dorsal.
Impresión: Enfermedad pulmonar difusa - quística y nódulos pulmonares parcialmente calcificados bilaterales sin cambios respecto al examen anterior.